Hallazgos:
Árbol traqueobronquial principal permeable. No se observa imágenes de condensación ni nódulos sospechosos. Superficies pleurales y pericardio sin alteraciones. Grandes vasos mediastínicos de trayecto y calibre normales. Corazón de tamaño normal. Linfonodos mediastínicos de tamaño normal. Imágenes escleróticas en cuerpos vertebrales y 8° costilla derecha, con aspecto de focos de enostosis.

Impresión:
Examen sin hallazgos sugerentes de diseminación secundaria. Focos escleróticos vertebrales y costales derechos sugerentes de focos de enostosis, sin cambios respecto a examen previo.